Informe de TC de tórax
Descripción de hallazgos: Tráquea y bronquios permeables, de calibre normal. Parénquima pulmonar de estructura conservada, sin focos de condensación. Pequeña opacidad nodular de 4 mm en el segmento basal lateral del lóbulo inferior izquierdo. Nódulo paracisural izquierdo de 3 mm. Nódulo de 2 mm en el segmento basal antero medial del lóbulo inferior izquierdo. No se observa derrame pleural. Grandes vasos de trayecto y calibre conservado. Corazón de tamaño normal. Pericardio sin alteraciones. Linfonodos hiliares y mediastínicos normales.
Impresión: Pequeño nódulo y opacidad nodular en el lóbulo inferior izquierdo de naturaleza indeterminada.